Hallazgos:
Árbol traqueobronquial principal permeable. Grandes vasos mediastínicos y sus principales ramas de calibre y trayecto conservado. Cámaras cardíacas de amplitud conservada. No observo linfonodos aumentados de tamaño a nivel del mediastino ni región hiliar. A nivel del lóbulo medio, segmento basal posterior y lateral del lóbulo inferior izquierdo y escasamente a nivel del segmento inferior de la língula se observan opacidades en vidrio esmerilado centrolobulillares, asociado a algunos engrosamientos septales e imágenes de árbol en brote. Nodulo de 5 mm de diámetro con atenuación en vidrio esmerilado en el segmento apical del lobulo superior derecho. Nódulo de 2 mm de diámetro en segmento lateral del lobulo medio Dos nódulos de 2 mm en segmento ápico-posterior del lóbulo superior izquierdo y uno con atenuación en vidrio esmerilado de 5 mm de diámetro.. No se observa derrame pleural ni neumotórax.

Impresión diagnóstica:
Hallazgos sugerentes de proceso infeccioso-inflamatorio agudo en los segmentos pulmonares mencionados. Nódulos pulmonares de aspecto indeterminado.